Hallazgos: Árbol traqueo bronquial principal permeable. No observo focos de condensación ni nódulos sospechosos. Nódulos calcificados bilaterales, benignos. No observo derrame pleural. Corazón de tamaño normal. Pericardio sin alteraciones. Grandes vasos mediastínicos de calibre y trayecto normales. Mínimas placas calcificadas aórticas. Linfonodos mediastínicos de tamaño normal. Esqueleto torácico sin lesiones óseas traumáticas ni destructivas evidentes. Nódulo suprarrenal derecho de 19 mm, compatible con adenoma.
Impresión: Nódulo suprarrenal derecho, compatible con adenoma. Mínima ateromatosis aórtica.